DESCRIPCIÓN DE HALLAZGOS:
Arbol traqueo bronquial principal permeable. Dos nódulos de 3 mm, uno apico posterior del lóbulo superior izquierdo y otro en segmento superior del lóbulo inferior izquierdo permanecen estables. No se observa otros nódulos. Corazón y grandes vasos a nivel del mediastino de calibre y trayecto normales. No hay adenopatías mediastínicas. No se demostró lesiones óseas en el tórax. No hay derrame pleural ni neumotórax.

IMPRESIÓN:
Sin evidencias de diseminación torácica.